Informe de TC de tórax

Antecedentes clínicos:
Insuficiencia respiratoria. Nódulos pulmonares.

Hallazgos:
Incontables nódulos pulmonares bilaterales de distintos tamaños, que varían entre 4 y 26 mm, compatibles con metástasis. Derrame pleural bilateral mayor a derecha. Atelectasia en el lóbulo inferior derecho, asociado al derrame. Aorta torácica y arteria pulmonar de calibre conservado. Aterosclerosis aórtica. Corazón de tamaño normal. Adenopatías mediastínicas de hasta 20 mm, la mayor de ellas en la ventana aortopulmonar. No se observan lesiones óseas.

Impresión:
Hallazgos compatibles con metástasis pulmonares. Adenopatías metastásicas. Derrame pleural bilateral mayor derecha.